Tomografía computada de tórax
Hallazgos: Examen técnicamente adecuado, con buena opacificación de la arteria pulmonar y sus ramas. No se observan defectos de llene en el árbol arterial pulmonar compatibles con trombos. Tronco de la arteria pulmonar de 26 mm de diámetro. Cámaras cardiacas de tamaño conservado, con relación VD/VI < 1. Grandes vasos mediastínicos sin alteraciones. Placas de ateroma mixtas en aorta torácica y vasos supraaórticos. Calcificaciones de arterias coronarias. Esclerosis cálcica de la válvula aórtica. No se observan linfonodos mediastínicos aumentados de tamaño. Linfonodo hiliar derecho de 9 mm calcificado. Superficies pleurales y pericardio sin alteraciones. Árbol traqueo-bronquial principal permeable. No se observan focos de condensación ni nódulos pulmonares sospechosos mayores de 5 mm. Finas bandas atelectásicas subsegmentarias basales izquierdas. Esqueleto torácico sin lesiones de aspecto agresivo. Bocio tiroideo. Hígado de tamaño conservado, de contorno nodular.
Impresión diagnóstica: Examen sin evidencias de tromboembolismo pulmonar. Ateromatosis aortocoronaria y de vasos supraaórticos. Algunos signos de daño hepático crónico. Bocio tiroideo.